Informe de TC de tórax

Descripción de hallazgos:
Árbol traqueo-bronquial principal permeable, con aumento del diámetro de la tráquea, que el alcanza hasta 32 mm de diámetro mayor. Patrón reticular de distribución subpleural, mayor hacia las bases pulmonares asociado a bronquiectasias por tracción bilateral y vidrio esmerilado. El patrón es homogéneo con predominio basal. Foco de condensación en língula del lóbulo superior izquierdo, con áreas de vidrio esmerilado adyacente y dilatación bronquial, de mayor tamaño que en examen previo. Leve enfisema paraseptal. Superficies pleurales y pericardio sin alteraciones. Corazón de tamaño normal. Ateromatosis cálcica de la aorta, arteria braquiocefálica derecha y carótida izquierda. Grandes vasos mediastínicos de calibre y trayecto normales. No se observan linfonodos mediastínicos aumentados de tamaño. Esqueleto torácico sin lesiones traumáticas ni infiltrativas evidentes. Incidentalmente en cortes de abdomen se observa colelitiasis y un quiste renal izquierdo de aspecto simple.

Impresión:
Signos de enfermedad pulmonar difusa con patrón sugerente de NSIP. Foco de condensación persistente en el lóbulo superior izquierdo, que plantea el diagnóstico de una enfermedad neoplásica. Ateromatosis aórtica y coronaria.